Descripción de hallazgos:
Examen técnicamente adecuado. Arteria pulmonar, lobares y segmentarias bien opacificadas. Se observan múltiples defectos de llene central, asociada a dilatación del vaso, que compromete la arteria pulmonar derecha distal, para el lóbulo superior, la interlobar, del lóbulo inferior y segmentarias derechas. A la izquierda está comprometida la rama basal posterior del lóbulo inferior. La arteria pulmonar mide 26 mm, el índice VD/VI es normal. La silueta cardiaca y los vasos mediastínicos son de tamaño normal. Árbol tráqueo-bronquial principal permeable. Pequeña opacidad subpleural en forma de cuña asociado a imágenes aéreas en su interior en el segmento basal posterior derecho. Dilatación bronquial adyacente. Opacidades en banda asociada a opacidades nodulares, algunas calcificadas basales derechas, posiblemente atelectásicas. No se observa derrame pleural. No se observa linfonodos mediastínicos aumentados de tamaño.

Impresión:
Tromboembolismo pulmonar bilateral que compromete ramas lobares derechas y segmentaria izquierda, de aspecto reciente, con imagen sugerente de infarto pulmonar en LID, sin signos de sobrecarga de VD. Bandas parenquimatosas en LID, de aspecto atelectásico.